Antecedentes:
Gastrectomía total por cáncer gástrico el 2019, actualmente en quimioterapia. Se dispone de tomografía del 09/04/2020 para comparar.

Hallazgos:
Árbol traqueobronquial principal permeable. Las opacidades en el segmento anterior del lóbulo superior derecho han aumentado de tamaño y extensión en forma progresiva desde el primer examen en agosto 2019. En algunas es clara su relación con el lumen bronquial, en otras, sin embargo, no es posible precisar esta relación. La de mayor tamaño actualmente mide 11 mm de diámetro. No se observa derrame pleural ni engrosamientos pleurales. Grandes vasos mediastínicos de calibre normal. Ateromatosis cálcica aórtica. Corazón de tamaño normal, sin derrame pericárdico. Linfonodos mediastínicos sin cambios. Tiroides aumentada tamaño, con nódulos hipodensos de hasta 15 mm. No se observa lesiones óseas sospechosas. Reservorio de quimioterapia en región pectoral derecha con extremo distal del catéter en vena cava superior.

Impresión:
Opacidades pulmonares del segmento anterior del LSD con progresivo crecimiento. No es posible precisar su naturaleza con este método. Ateromatosis aórtica. Bocio nodular.